Descripción de hallazgos: Se logra adecuado contraste a nivel de arteria pulmonar y ramas segmentarias. No se observan defectos de llene sugerentes de trombos. Numerosas adenopatias confluentes, algunas de aspecto necrótico, en cadena yugular interna, pretraqueal e hiliares ipsilaterales, de hasta 6 cm, las que determinan compromiso de las ramas arteriales segmentarias de los lóbulos superior y medio derecho y engloban el bronquio fuente derecho. Arteria pulmonar a nivel de la bifurcación aumentada de calibre, mide 34mm. Cámaras cardiacas aumentadas de tamaño. Válvulas protésicas en posición mitro-aórtica. Árbol tráqueo-bronquial principal izquierdo permeable. Grandes vasos mediastínicos de trayecto normal. Enfisema centro acinar bilateral, de predominio en ambos vértices. Múltiples imágenes nodulares en el parénquima pulmonar, bilaterales, la mayor de ellas en el segmento basal posterior derecho, de 4 mm, sin calcificaciones en su espesor. Leve derrame pleural derecho. Placas de ateroma calcificadas en aorta torácica. Suturas metálicas en esternón.
Impresión: Examen sin evidencias de tromboembolismo pulmonar. Conglomerado de adenopatias, algunas necróticas, en la ubicación descrita. Enfisema bilateral, de predominio en ambos vértices. Múltiples nódulos pulmonares de aspecto indeterminado. Leve derrame pleural derecho. Cardiomegalia. Válvulas protésicas en posición mitro-aórtica. Ateromatosis calcica aortica.